Tomografía computada de tórax

Hallazgos:
Árbol tráqueo-bronquial principal permeable. Grandes vasos mediastínicos de trayecto y calibre normal. Nódulo sólido, bien definido de 4,4mm en segmento apicoposterior del lóbulo superior izquierdo, con densidad de partes blandas, de aspecto indeterminado. Pulmones bien insuflados. Condensación en segmento basal posterior y basal lateral izquierdo, con algunas imágenes con patron de condensación perilobulillar. Opacidades subpleurales basales derechas, posiblemente por fenómenos hipoventilatorios. No se observa derrame pleural. No se observa linfonodos mediastínicos aumentados de tamaño. Corazón de tamaño normal.

Impresión diagnóstica:
Condensación basal izquierda con patron perilobulillar aislado ¿neumonía organizada? Nódulo pulmonar de aspecto indeterminado en LSI.